TOMOGRAFÍA COMPUTADA DE TÓRAX

HALLAZGOS:
Cambios post quirúrgicos de lobectomía media. Pequeño bolsillo de líquido triangular adyacente al plano de sutura. Árbol traqueo-bronquial principal permeable. No se observa imágenes de condensación. Pequeño foco de vidrio esmerilado en el segmento basal anterior del lóbulo inferior derecho. Persiste el nódulo en vidrio esmerilado de 4 mm en el segmento ápico posterior del lóbulo superior izquierdo (imagen 101), sin cambios. No han aparecido nuevos nódulos. Moderado derrame pleural derecho, con densidad de agua, sin signos de loculación ni engrosamientos pleurales. Corazón de tamaño normal. Ateromatosis coronaria. Pericardio sin alteraciones. Grandes vasos mediastínicos de calibre conservado. Reservorio de quimioterapia pectoral derecho con extremo distal del catéter en vena cava superior. No se observan adenopatías mediastínicas, hiliares ni axilares. Esqueleto torácico sin lesiones de aspecto agresivo.

IMPRESIÓN:
Derrame pleural derecho moderado. Foco de vidrio esmerilado en el lóbulo inferior derecho, pudiera ser de origen inflamatorio. Ateromatosis coronaria.